Tomografía computada de tórax
Hallazgos: Árbol traqueobronquial permeable. No se observa imágenes de condensación ni nódulos sospechosos. Pequeño nódulo de 2 mm en el ápice del LSD (Imagen 95), sin cambios. Pequeño quiste de 8 mm en segmento basal medial del lóbulo inferior derecho, sin cambios. Superficies pleurales y pericardio sin alteraciones. Corazón de tamaño normal. Grandes vasos mediastínicos de trayecto y calibre normales. No se observan linfonodos mediastínicos aumentados de tamaño. Esqueleto torácico sin lesiones infiltrativas evidentes. Fracturas no desplazadas de arcos costales anteriores 8º y 9º derechos, con signos de consolidación en evolución. Pequeños nódulos hipodensos en el lóbulo tiroideo izquierdo.
Impresión: Examen sin hallazgos sugerentes de diseminación torácica. Pequeños nódulos tiroideos izquierdos.